Descripción de hallazgos:
Árbol traqueo-bronquial principal permeable. Imagen de condensación del segmento posterior del lóbulo superior derecho de morfología triangular, de contornos parcialmente definidos y leve retracción de la cisura mayor. Presenta amplia base pleural con aumento de la densidad tejido pos está pleural, sin signos de invasión de estructuras. En centro de menor densidad compatible con necrosis que mide 20 mm de diámetro y una pequeña burbuja aérea adyacente. Leve dilatación bronquial de bronquios subsegmentarios en el segmento posterior y pequeños nódulos centrolobulillares. Nódulo peribronquial en el lóbulo inferior derecho de 6 mm (imagen 207). Banda cicatricial en la región apical derecha con una opacidad nodular asociada de 8 mm. Nódulo de 4 mm en el segmento anterior del lóbulo superior izquierdo (imagen 88). Bandas atelectasicas del segmento lingular inferior del lóbulo superior izquierdo y del segmento medial del lóbulo medio derecho. Superficies pleurales y pericardio sin alteraciones. Corazón de tamaño normal. Grandes vasos mediastínicos de trayecto y calibre normales. No se observan linfonodos mediastínicos aumentados de tamaño. Linfonodos hiliares derechos levemente aumentados de tamaño. Esqueleto torácico sin lesiones.

Impresión diagnóstica:
Foco de condensación con centro necrótico en el segmento posterior del lóbulo superior derecho. Nódulos pulmonares inespecíficos. Atelectasias bilaterales. Se sugiere controlar hasta resolución.